Informe de TC de tórax
Hallazgos: Árbol traqueo bronquial principal permeable. No se observan focos de condensación ni nódulos sospechosos. Nódulo calcificado de 3 mm en segmento superior del LII, benigno. Bandas atelectásicas bibasales. Superficies pleurales y pericardio sin alteraciones. Corazón de tamaño normal. Grandes vasos mediastínicos de trayecto y calibre conservados. Tronco de la arteria pulmonar mide 29 mm. Adenopatía paratraqueal inferior derecha superior de 14 mm de diámetro menor. Pequeñas adenopatías epipericárdicas bilaterales de hasta 8 mm. Hernia hiatal, con ascenso del fondo y parte del cuerpo gástrico al tórax. Colecistolitiasis. Esteatosis hepática difusa. Adenopatías en el hilio hepático de hasta 11 mm sin cambios. No se observa lesiones óseas de aspecto agresivo. Hemangioma del cuerpo vertebral T12.
Impresión diagnóstica: Adenopatías paratraqueal derecha y epipericárdicas, de naturaleza indeterminada. Hernia hiatal no complicada. Colecistolitiasis. Esteatosis hepática.